Hallazgos:
Aorta torácica permeable y de calibre conservado, sin flap de disección, hematoma intramural ni cambios inflamatorios perivasculares. No se observa signos de sangrado activo intratorácico. Placas de ateroma parcialmente calcificadas parietales aórticas. Troncos supraaórticos permeables y de calibre normal en el origen. Tronco de la arteria pulmonar de calibre normal, sin trombos en sus ramas principales. Corazón de tamaño normal. Calcificaciones en arterias coronarias. No se observa derrame pericárdico. No se observa adenopatías mediastínicas. Derrame pleural moderado a derecha y laminar a izquierda, con densidad de agua y sin signos de loculación. Catéteres centrales bilaterales, con extremos en vena cava superior. Atelectasia de gran parte del lóbulo inferior derecho. Vía aérea principal permeable. No se observa condensaciones ni nódulos pulmonares de carácter sospechoso. Acuñamiento del cuerpo vertebral T7.

Impresión:
Moderado derrame pleural derecho y laminar izquierdo. Ateromatosis aortocoronaria. Acuñamiento vertebral dorsal medio.